TC de tórax

Descripción de hallazgos:
Examen técnicamente adecuado, con buena opacificación de la arteria pulmonar y sus ramas. Se observan defectos de llene compatibles con trombos filiformes en ramas segmentarias basales derechas con compromiso de la arteria interlobar y ramas segmentarias de los segmentos ápicoposterior, lingular y basal anteromedial a izquierda, de menor cuantía respecto a estudio previo. Tronco de la arteria pulmonar de 24 mm de diámetro. Cámaras cardiacas de tamaño conservado, con relación VD/VI < 1. Grandes vasos mediastínicos sin alteraciones. No se observan linfonodos mediastínicos aumentados de tamaño. Superficies pleurales y pericardio sin alteraciones. Árbol traqueo-bronquial principal permeable. No se observan focos de condensación si áreas sugerentes de infartos. Atelectasia subsegmentaria basal derecha. Nódulo sólido del segmento superior del lóbulo inferior derecho de 17mm, sin cambios. Esqueleto torácico sin lesiones traumáticas ni infiltrativas evidentes. Resto sin variaciones significativas.

Impresión diagnóstica:
Tromboembolismo pulmonar reciente que compromete la arteria interlobar y ramas segmentarias de ambos pulmones, con signos de repermeabilización parcial, sin sobrecarga derecha. Nódulo pulmonar derecho sólido sospechoso, sin cambios.